Tomografía computada de tórax
Hallazgos: Árbol traqueo-bronquial principal permeable. Nódulo pulmonar de 6 mm en segmento anterior de lóbulo superior derecho (imagen 121). Nódulo 4 mm en segmento apical del lóbulo superior derecho (imagen 57) calcificado, benigno. Nódulos paracisural izquierdo (imagen 143) y de cisura mayor derecho (imagen 193) el mayor de 6 mm. Mínimo enfisema paraseptal y centrolobulillar en pulmón izquierdo. No se observa focos de condensación. No se observa derrame pleural ni pericárdico. Corazón de tamaño normal. Stent en arteria coronaria descendente anterior. Calcificación en coronaria derecha y en arco aórtico. No se observa calcificaciones en la raíz aórtica ni en la aorta ascendente. No se observa adenopatías mediastínicas. Nódulo sólido paratraqueal superior izquierdo de 32 mm, posiblemente de origen tiroideo. Imagen nodular lítica bien delimitada en cuerpo vertebral de T11, con tenue borde esclerótico, de aspecto no agresivo. Lesión predominantemente hipodensa renal izquierda, con pequeñas áreas de mayor densidad ubicada en el polo superior, de 50 mm.
Impresión: Pequeños nódulos pulmonares bilaterales, inespecíficos. Mínimo enfisema pulmonar. Ateromatosis coronaria y aórtica. Nódulo tiroideo izquierdo. Nódulo renal izquierdo, que puede corresponder a quiste.